INFORME DE TC DE TÓRAX

HALLAZGOS:
Masa pulmonar en el lóbulo inferior izquierdo, mal delimitada por atelectasia obstructiva, de 11.5 x 7.6 cm aproximadamente en el plano axial, con centro necrótico. Presenta amplio contacto con pared posterolateral y contorno mediastinico. Comprime y obstruye el bronquio para el LII lo que determina atelectasia completa de los segmentos basales. Opacidad en vidrio esmerilado de 23 mm en periferia de segmento superior de LID. Nódulo de 10 mm en segmento anterior de LSI sospechoso de un implante secundario. Árbol tráqueo-bronquial principal permeable. Grandes vasos mediastínicos de trayecto y calibre normal. Calcificaciones aórticas y coronarias. Enfisema paraseptal y centrolobulillar de predominio en lóbulos superiores. No se observa derrame pleural. Linfonodos mediastínicos paratraqueales bilaterales, de la ventana aortopulmonar e hilares izquierdos aumentados de tamaño Corazón de tamaño normal. Cambios post cirugía de revascularización miocárdica. Via venosa con extremo en auricular derecho. Fractura costal derecha de C10

IMPRESIÓN:
Masa pulmonar izquierda de aspecto neoplásico. Adenopatías mediastínicas e hiliares izquierdas. Nódulo pulmonar izquierdo que puede corresponder a un implante secundario. Enfisema pulmonar.